Tomografía computada de tórax

Hallazgos:
Árbol tráqueo bronquial principal permeable. No se observa imágenes de condensación. Pequeño nódulo pulmonar de 2 mm. en el segmento anterior del lóbulo superior izquierdo (imagen 125), sin cambios respecto a estudio previo. No se observan nuevos nódulos. Superficies pleurales y pericardio sin alteraciones. Corazón de tamaño normal. Grandes vasos mediastínicos de calibre y trayecto conservados. El tronco de la arteria pulmonar mide 27 mm. Catéter reservorio en región supraclavicular, con extremo distal en vena cava superior, sin trombos en su trayecto. No se observan linfonodos mediastínicos, supraclaviculares ni axilares aumentados de tamaño. No se observan lesiones óseas destructivas en esqueleto torácica.

Impresión:
Pequeño nódulo pulmonar izquierdo, estable, de naturaleza indeterminada.